TC de tórax

Hallazgos:
Arbol traqueo bronquial principal permeable. Estructuras vasculares y mediastínicas sin alteraciones. No se observa linfonodos mediastínicos aumentados de tamaño. Cámaras cardiacas de tamaño normal. Insuflación pulmonar adecuada. No observo nódulos pulmonares.

Impresión:
Examen sin evidencias de diseminación intratoracica en su enfermedad de base.